Informe de TC de tórax
Descripción de hallazgos: Examen técnicamente adecuado, con buena opacificación de la arteria pulmonar y sus ramas. Se observa defectos de llene hipodensos, centrales, compatibles con trombos, en las ramas arteriales subsegmentarias del segmento posterior del lóbulo superior derecho y en la rama para el segmento lateral del lóbulo inferior derecho. Tronco de la arteria pulmonar de 28 mm de diámetro. Corazón aumentado de tamaño, a expensas del ventrículo izquierdo, con relación VD/VI < 1. Pericardio sin alteraciones. Ateromatosis coronaria. Calcificaciones del plano valvular aórtico. Extenso compromiso ateromatoso hipodenso difuso y circunferencial, con calcificaciones marginales, con extensión a troncos supraaórticos. No se observa linfonodos mediastínicos aumentados de tamaño. Árbol traqueo-bronquial principal permeable. Pulmones sin imágenes de condensación. Bronquiectasias cilíndricas y quísticas en el segmento posterior del lóbulo inferior derecho. Opacidad en vidrio esmerilado, mal definida, en la periferia del segmento lateral del lóbulo medio. Nódulo de 3 mm, calcificado, en la periferia del segmento basal lateral del lóbulo inferior derecho, de aspecto benigno. Nódulo de 6 mm, de morfología triangular, yuxtacisural, en el segmento basal anteromedial del lóbulo inferior izquierdo, con aspecto de linfonodo intrapulmonar. Atelectasias subsegmentarias bibasales. No se observa derrame pleural. Esqueleto torácico sin lesiones traumáticas ni infiltrativas evidentes.
Impresión: Tromboembolismo pulmonar segmentario en lóbulo inferior derecho y subsegmentario en lóbulo superior derecho. Ateromatosis aorto-coronaria. Bronquiectasias cilíndricas y quísticas en el segmento posterior del lóbulo inferior derecho. Opacidad en vidrio esmerilado, en el segmento lateral del lóbulo medio, que puede ser un pequeño foco inflamatorio o sangramiento pulmonar.